TC DE TÓRAX
DESCRIPCIÓN DE HALLAZGOS: Tráquea y bronquios permeables, de calibre normal. Derrame pleural mayor a derecha. Condensación en ambos lóbulos inferiores y en lóbulo medio asociado al derrame. El nódulo del lóbulo medio actualmente no se observa debido a la condensación del lóbulo medio. No han aparecido otros nódulos. Grandes vasos de trayecto y calibre normal. Corazón de tamaño normal. El nódulo mediastínico descrito en estudios previos corresponde a una dilatación focal de aspecto aneurismático parcialmente trombosado de una arteria bronquial que mide 14 mm de diámetro. No se observan evidentes lesiones óseas.
IMPRESIÓN: Derrame pleural bilateral. Condensación y disminución de volumen del lóbulo inferior y lóbulo medio asociado a un derrame. El lóbulo mediastínico descrito en estudios previos corresponde a una dilatación aneurismática de una arteria bronquial.